Tomografía computada de tórax

Hallazgos:
Árbol traqueobronquial principal permeable. No se observa focos de condensación. Persiste la opacidad en vidrio esmerilado en el segmento apical del lóbulo superior derecho (imagen 86), sin cambios significativos, así como los nódulos pulmonar subpleurales sólidos menores de 3 mm en lóbulos superiores. No se observa derrame pleural ni pericárdico. Corazón de tamaño normal. Calcificaciones en arterias coronarias. Grandes vasos mediastínicos de trayecto calibre habituales. Placas de ateroma calcificadas en el arco aórtico, origen de subclavia izquierda y aorta descendente. No se observan adenopatías mediastínicas, hiliares ni axilares. En el lóbulo tiroideo derecho se observa un nódulo tiroideo hipodenso de 12 mm, estable. Reservorio de quimioterapia en el espesor del tejido celular subcutáneo de la región pectoral derecha con extremo distal de vena cava superior. Osteopenia difusa, con fracturas por insuficiencia de T12 y superior de L1 conocidas sin cambios. Lesiones escleróticas en los cuerpos vertebrales C7 y T11 sin variaciones. Pequeñas calcificaciones mamarias bilaterales sin cambios.

Impresión diagnóstica:
Sin evidencia de diseminación torácica. Estabilidad de la opacidad en vidrio esmerilado y de los pequeños nódulos subpleurales de lóbulos superiores, de naturaleza indeterminada. Nódulo tiroideo derecho sin cambios. Ateromatosis aortocoronaria y de troncos supraaórticos.